Hallazgos: Importante enfisema subcutáneo y neumomediastino en la región principalmente superior. La pared de la vía aérea se observa de características normales, sin evidentes soluciones de continuidad. Tubo traqueal bien posicionado. Leve neumotórax bilateral. Tubos de drenaje pleural en ambos hemitórax. Condensación perihiliar bilateral mayor a derecha. Derrame pleural bilateral asociado a condensación y disminución de volumen en ambos lóbulos inferiores. Grandes vasos de trayecto y calibre conservado. Catéter de Swan Ganz en arteria segmentaria para el lóbulo medo. Discreto derrame pericárdico y escasa cantidad de gas en el pericardio. No se observan colecciones mediastínicas. Tubos de drenaje mediastínicos. Suturas metálicas esternales.
Impresión diagnóstica: Importante enfisema subcutáneo y neumomediastino. No se observan evidentes lesiones de la vía aérea. Leve neumotórax bilateral. Derrame pleural bilateral leve a moderado. Condensación atelectásica en ambos lóbulos inferiores. Condensación perihiliar bilateral que puede corresponder a edema pulmonar.